INFORME DE TC DE TÓRAX

HALLAZGOS:
Examen técnicamente adecuado, con buena opacificación de la arteria pulmonar y sus ramas. No se observan defectos de llene en el árbol arterial pulmonar compatibles con trombos. Tronco de la arteria pulmonar de 36 mm de diámetro, sin cambios. Aumento de tamaño de las cámaras cardiacas, con relación VD/VI < 1. Calcificaciones coronarias y en la válvula aórtica. Aorta de calibre conservado con múltiples placas ateromatosas calcificadas en su segmento ascendente, arco y segmento descendente. No se observan linfonodos mediastínicos aumentados de tamaño. Superficie pleural sin alteraciones. Leve derrame pericárdico. Árbol traqueo-bronquial principal permeable. Leve enfisema centrolobulillar. No se observan imágenes de condensación ni nódulos sospechosos. Esqueleto torácico sin lesiones traumáticas ni infiltrativas evidentes. Nódulo hipodenso suprarrenal izquierdo conocido, mide 10 mm.

IMPRESIÓN:
Examen sin evidencias de tromboembolismo pulmonar. Cardiomegalia. Calcificaciones aorto-coronarias y de la válvula aórtica. Derrame pericárdico leve. Dilatación del tronco de la arteria pulmonar. Enfisema pulmonar leve. Nódulo suprarrenal izquierdo conocido.